INFORME DE TC DE TÓRAX
DESCRIPCIÓN DE HALLAZGOS: Árbol traqueo bronquial principal permeable. No se observa nódulos pulmonares. No se observa derrame pleural. Cámaras cardiacas de tamaño normal. Las estructuras vasculares mediastínicas no presentan alteraciones. No se observa linfonodos mediastínicos aumentados de tamaño. Catéter de quimioterapia con su extremo distal.
IMPRESIÓN: Examen sin signos sugerentes de lesión intratorácica en su enfermedad de base.